Tomografía computada de tórax
Descripción de hallazgos: Árbol traqueo- bronquial principal permeable. Marcada inhomogenidad en la atenuación del parénquima y de la vascularización pulmonar, configurando patrón de atenuación en mosaico, asociado a bronquiectasias , bronquiolectasias e impactación mucosa bronquial. Nódulos centrolobulillares bilaterales, asociado a engrosamiento bronquial que predomina en lóbulos superiores, medio y lóbulo inferior izquierdo. Cicatrices retráctiles en ambos vértices pulmonares. Dos nódulos sólidos de 3 y 2 mm en el segmento anterior del lóbulo superior derecho (imagen 173 y 153 respectivamente). Dos nódulos sólidos de 4 y dos de 2 mm en lóbulo superior izquierdo (imágenes 159,166,189 y 191) Dos nódulos sólidos de 3 mm (imagen 184), uno de 5 mm (imagen 191) y uno de 3 mm (imagen 204) en el lóbulo inferior izquierdo. Trazas de enfisema centrolobulillar. No se observa derrame pleural. Superficies pleurales y pericárdica sin alteraciones. Corazón de tamaño normal. Grandes vasos mediastínicos de trayecto y calibre conservados. Algunas placas de ateroma calcificadas aórticas. Linfonodo subcarinal calcificado. No se observan adenopatías mediastínicas. En el esqueleto torácico no se observan lesiones óseas destructivas.
Impresión: Múltiples nódulos sólidos bilaterales, de naturaleza indeterminada. Se sugiere controlar. Hernia difusa severa de la vía aérea caracterizada por bronquiectasias, bronquiolitis obliterativa e impactación mucosa. Cicatrices pulmonares en ambos vértices.